Hallazgos:
Árbol traqueo-bronquial principal permeable. Se observa imagen nodular de contenido adherido y paredes imperceptibles en el aspecto posterior derecho de la tráquea que mide 12 mm. Se observan bronquiectasias cilíndricas en los bronquios segmentarios para lóbulo inferior izquierdo y en segmento anterior del lóbulo superior derecho. algunas de ellas presentan impactaciones mucosas. Enfisema paraseptal y centrolobulillar en ambos campos pulmonares. En los segmentos apical y anterior de lóbulo superior derecho se observa foco de condensación rodeada por imagen en vidrio esmerilado, con cavitación central de contenido aéreo e imágenes nodulares de bordes mal definidos e hipodensas. Imagen de similares características pero de menor extensión se observa en la língula. Otra imagen en vidrio esmerilado extensas se observa en lóbulo medio. Nódulo sólido de 3 mm en segmento anterior del lóbulo superior izquierdo (imagen 92), uno de 6 mm en el segmento basal posterior del lóbulo inferior ipsilateral (imagen 196), otro de 4 mm en el segmento apicoposterior de lóbulo superior izquierdo (imagen 43). No se observa derrame pleural ni pericárdico. Corazón de tamaño normal. Ateromatosis cálcica en el cayado aórtico, la cual se extiende hacia los segmentos los vasos supraaórticos sin determinar estenosis significativa. Múltiples adenopatías subcarinales, hiliares, pretraqueales inferiores (estas últimas hasta de 13 mm de diámetro en su eje corto) Esqueleto torácico sin lesiones.

Impresión diagnóstica:
Focos de condensación bilaterales, a derecha cavitado, asociado a adenopatías mediastínicas, de posible etiología infecciosa. Bronquiectasias cilíndricas bilaterales, algunas con impactación mucosa. Imagen tráqueal posterior sugerente de divertículo traqueal. Nódulos pulmonares izquierdos de aspecto inespecífico.